INFORME DE TC DE TÓRAX

DESCRIPCIÓN DE HALLAZGOS:
Árbol tráqueo-bronquial principal permeable. Suturas metalizas en relación a aorta ascendente y tronco de la arteria pulmonar. No se observa colecciones liquidas en mediastino. Focos de opacidad en vidrio esmerilado bilateral de predominio perihiliar. Leve a moderado derrame pleural derecho con atelectasia pasiva del parénquima pulmonar adyacente. No se observa linfonodos mediastínicos aumentados de tamaño. Suturas metálicas esternales Electrodos de estimulación epipericárdica.

IMPRESIÓN DIAGNÓSTICA:
Las imágenes pulmonares pueden corresponder a focos infecciosos Derrame pleural derecho.